Tomografía computada de tórax
Hallazgos: Árbol traqueobronquial principal permeable. Pulmones sin imágenes de condensación. No se observa el nódulo en língula descrito previamente ni otros nódulos mayores de 4 mm. Finas calcificaciones pleurales apicales bilaterales, inespecíficas. No se observa derrame pleural. Superficie pericárdica sin alteraciones. Corazón de tamaño normal. Grandes vasos mediastínicos de calibre normal. Vena cava superior izquierda persistente drenando en el seno coronario. No se identifica vena innominada. No se observa linfonodos mediastínicos aumentados de tamaño. No se observa lesiones óseas traumáticas ni destructivas. Cambios quirúrgicos en el esófago distal.
Impresión: Resolución del derrame pleural izquierdo y del nódulo lingular. Vena cava superior izquierda persistente.